Hallazgos: Adecuado contraste de la arteria pulmonar y sus ramas principales. Defectos de llene en las ramas arteriales para los segmentos superior del lóbulo inferior derecho y basal posterior del lóbulo inferior izquierdo compatibles con trombos. Corazón de tamaño normal, con una relación VD/VI menor a 1. Arteria pulmonar de calibre normal. Árbol tráqueo-bronquial principal permeable. Grandes vasos mediastínicos de trayecto y calibre normales. Pulmones bien insuflados, sin focos de condensación. Atelectasias lineales en el lóbulo inferior izquierdo. No se observa derrame pleural. No se observa linfonodos mediastínicos aumentados de tamaño.
Impresión: Tromboembolismo pulmonar segmentario sin evidencias de sobrecarga ventricular derecha.